DESCRIPCIÓN DE HALLAZGOS:
Reservorio de quimioterapia en la región pectoral derecha con extremo distal insinuado en aurícula derecha. Vía aérea principal permeable. Disminución de tamaño de la lesión nodular en el segmento posterior del lóbulo superior derecho (imagen 112), mide 3 mm (previo 5 mm). Pequeñas lesiones quísticas residuales en algunos sitios de los implantes secundarios previamente descritos, de 5 mm en el segmento posterior del lóbulo superior derecho (imagen 135), de 5 mm en el segmento ápicoposterior del lóbulo superior izquierdo (imagen 103), de 5 mm en la língula (imagen 140) y de 9 mm el segmento basal lateral del LII (imagen 223). No se identifica focos de condensación ni derrame pleural. Masa de partes blandas supraclavicular izquierda de mayor tamaño en estudio anterior, con centro hipodenso que sugiere necrosis, de 38 x 33 x 60 mm y otra cervical inferior, lateral a la masa descrita previamente y de similares características, de 18 x 20 x 26 mm. La masa de mayor tamaño desplaza la carótida hacia anterior e impresiona comprimir la vena yugular interna. El lumen de la vena yugular no es visible en el tercio distal. La lesión de mediastino posterior mal delimitadas y se observa como una aumento de densidad en relación a la pared posterior del esófago. La lesión retrocrural se observa de similar tamaño, pero con centro hipodenso, mide 12 mm en el eje menor. Corazón de tamaño normal. Pericardio sin alteraciones. No se observa linfonodos mediastínicos aumentados de tamaño. Esqueleto torácico sin lesiones traumáticas ni infiltrativas.

IMPRESIÓN:
Disminución de tamaño del nódulo pulmonar derecho y desaparición de la mayoría de los implantes pulmonares. Masa supraclavicular cervical izquierda con signos de necrosis, de mayor tamaño que en estudio anterior. Adenopatía retrocrural de similar tamaño.